Informe de TC de tórax

Hallazgos:
Árbol tráqueo-bronquial principal permeable. Grandes vasos mediastínicos de trayecto y calibre normal. Han desaparecido los micronódulos pulmonares periféricos y las adenopatías hiliares y mediastínicas. No se observa derrame pleural. Corazón de tamaño normal.

Impresión:
Control Sarcoidosis, con desaparicion del compromiso pulmonar y mediastínico.